Informe de TC de tórax

Hallazgos:
Árbol traqueo bronquial principal permeable. Pulmones adecuadamente insuflados, sin imágenes de condensación. Nódulo sólido de 3 mm en el lóbulo medio. Nódulo subsólido de 8 mm en el segmento apical del lóbulo superior derecho Superficies pleurales y mediastínicas sin alteraciones. Corazón de tamaño normal. Grandes vasos mediastinicos de calibre y trayecto normales. No se observan linfonodos mediastínicos aumentados de tamaño. Nódulo tiroideo derecho de 6 mm. Esqueleto torácico sin lesiones traumáticas ni destructivas.

Impresión:
Nódulo subsólido derecho, se sugiere control en tres meses. Nódulo pulmonar derecho sólido de aspecto indeterminado. Nódulo tiroideo derecho.